TC de tórax
Hallazgos: Tráquea y bronquios de calibre normal, permeables. No se identifica lesiones nodulares pulmonares ni áreas de condensación. Banda atelectásica lingular. No se identifica derrame pleural. Corazón de tamaño normal. Calcificaciones en arterias coronarias. Arteria pulmonar de calibre conservado. Aorta calibre y trayecto normales. No se identifica adenopatías en mediastino. No se han agregado lesiones óseas destructivas. Pequeño nódulo hipodenso tiroideo izquierdo.
Impresión: Examen sin evidencias diseminación al tórax por su enfermedad de base. Ateromatosis coronaria. Pequeño nódulo tiroideo izquierdo.